Tomografía computada de tórax

Hallazgos:
Pulmones poco insuflados con leve enfisema centrolobulillar, no se observa imágenes de condensación. Las alteraciones compatibles con enfermedad de la vía aérea pequeña son más sutiles respecto al examen previo. Nódulo de 3 mm endobronquial en el segmento anterior de lóbulo superior derecho (imagen 79), sin cambios. Ha aparecido un tenue nódulo de 5 mm en el segmento apical del lóbulo superior derecho (imagen 68). Escaso retículo periférico y algunas bronquiolectasias por tracción. Derrame pleural bilateral, moderado a izquierda asociado a atelectasias bibasales. Derrame pleural laminar derecho. Cardiomegalia, por crecimiento de las aurículas. Moderado derrame pericárdico con densidad algo mayor que el líquido. Linfonodo paratraqueal inferior derecho levemente aumentado de tamaño hasta 11 mm. Discreta dilatación de la aorta descendente torácica de hasta 33 mm y del tronco arterial pulmonar hasta 32 mm, ya descritas en exámenes previos. Ateromatosis aórtica, en troncos supraórticos y arterias coronarias. Bocio multinodular con algunas calcificaciones gruesas en lóbulo derecho que desplaza la tráquea y esófago hacia la izquierda y se extiende a mediastino superior. No se observa lesiones óseas destructivas. Cambios post quirúrgicos en lecho renal izquierdo asociados a retroneumoperitoneo, neumoperitoneo y líquido con densidad hemática en el lecho renal, que se extiende por la gotera parietocólica. Nódulos de aspecto quístico y cálculos en el riñón derecho, no obstructivos. Catéter central derecho con extremo distal en vena cava superior. Mínimo enfisema de partes blandas en pared abdominal izquierda.

Impresión diagnóstica:
Derrame pleural bilateral, mayor a izquierda. Atelectasias bibasales. Cambios post nefrectomía izquierda, con abundante contenido hemático en el lecho quirúrgico y gotera parietocólica izquierda, asociados a neumoperitoneo y retroneumoperitoneo. Pequeña adenopatía paratraqueal inferior derecha, inespecífica. Signos de enfermedad pulmonar intersticial leve. Ateromatosis aortocoronaria. Cardiomegalia. Moderado derrame pericárdico. Leve enfisema pulmonar. Bocio nodular endotorácico.